INFORME DE TC DE TÓRAX

HALLAZGOS:
Examen limitado por artefacto de movimiento que degrada la calidad de la imagen. Árbol tráqueo-bronquial principal permeable. Tubo endotraqueal con su extremo a 33 mm de la carina. Focos de condensación bilaterales, de predominio en lóbulos inferiores, mayores que en examen previo especialmente a derecha. Existen también opacidades en vidrio esmerilado bilaterales, de distribución difusa, mayores que en examen previo. Moderado derrame pleural izquierdo, asociado a atelectasia del LII. Derrame pleural laminar derecho. No se observa neumotórax. Corazón aumentado de tamaño. Dispositivo de marcapasos en región pectoral izquierda, con electrodos situados en aurícula derecha y ventrículo derecho, además de electrodos de estimulación epicárdica. Catéter venoso central yugular derecho con su extremo en aurícula derecha. Grandes vasos mediastínicos de trayecto y calibre normales. No se observan linfonodos mediastínicos aumentados de tamaño. Sonda enteral en el lumen esofágico, avanzada hasta el abdomen. Esqueleto torácico sin lesiones.

IMPRESIÓN DIAGNÓSTICA:
Signos de edema pulmonar. Condensación basal derecha que puede ser parte del edema o un foco infeccioso. Atelectasia en el lóbulo inferior izquierdo sin cambios. Moderado derrame pleural izquierdo, sin signos de tabicación. Cardiomegalia.